Informe de TC de tórax

Hallazgos:
Secuelas de tuberculosis con disminución de volumen global del pulmón izquierdo, cavidades residuales en las regiones apicales de ambos lóbulos superiores y bronquiectasias bilaterales mayores a izquierda, algunas de ellas quísticas. Moderado engrosamiento bronquial izquierdo y tapones mucosos. La lesión cavitada del lóbulo superior izquierdo se observa ocupada por una formación irregular de 3.8 x 2.4 cm lo que se asocia a condensación de parte del lóbulo superior adyacente y moderado engrosamiento pleural. Opacidades nodulares centrolobulillares escasas a izquierda. Condensación y disminución de volumen en la língula. Engrosamiento pleural en el lóbulo inferior izquierdo. Grandes vasos de calibre conservado. Corazón de tamaño normal. Adenopatías mediastínicas y parietales. Nódulos tiroideos izquierdos menores de 10 mm.

Impresión:
Secuela de tuberculosis. Hallazgos sospechosos de un Aspergiloma en cavidad del lóbulo superior izquierdo. Bronquiectasias bilaterales mayores a izquierda. Impactación mucosa de la vía aérea distal. Condensación en la língula y en el lóbulo superior izquierdo. Adenopatías mediastínicas y parietales